Tomografía computada de tórax

Descripción de hallazgos:
Vía aérea principal permeable. Algunas opacidades nodulares pulmonares izquierdas sin cambios de tamaño. Persisten elementos de enfermedad pulmonar difusa con fibrosis, sin variaciones respecto a estudio previo. No se observa focos de condensación. No se observa derrame pleural. Grandes vasos mediastínicos de calibre conservado, con placas calcificadas parietales aórticas y en troncos supraaórticos. Corazón de tamaño normal. Calcificaciones en arterias coronarias. Linfonodos mediastínicos menores de 10 mm. Pequeña hernia hiatal por deslizamiento. Imágenes focales hipodensas renales derechas, posiblemente quistes. Nódulo sólido hiperdenso de 7 mm en el plano cutáneo de la pared anterior derecha del tórax (previamente medía 3 mm). Acuñamiento de cuerpo vertebral T9 y disminución de altura de cuerpos dorsales inferiores.

Impresión:
Enfermedad pulmonar difusa con fibrosis sin variaciones respecto a estudios previos. Pequeños nódulos pulmonares bilaterales sin cambios. Ateromatosis cálcica aórtica, de troncos supraaórticos y arterias coronarias. Pequeño nódulo sólido del plano cutáneo de la pared anterior del tórax de naturaleza indeterminada. Aplastamiento vertebral de T9.